HALLAZGOS: Se logra adecuado contraste a nivel de arteria pulmonar y ramas segmentarias. No se observan defectos de llene sugerentes de trombos. Arteria pulmonar de calibre normal, mide 23 mm. Resto de los vasos mediastínicos de trayecto y calibre normales. Ateromatosis aórtocoronaria y de vasos supraaórticos, sin cambios. Cámaras cardiacas de tamaño normal, sin desviación de septo y con relación VD/VI menor a 1. Electrodos epipericárdicos con extremos distales proyectados en aurícula y ventrículo derechos Vía aérea principal permeable. No se observan focos de condensación ni nódulos sospechosos. Pequeños nódulos calcificados pulmonares derechos, benignos. Atelectasias parciales de los segmentos basales del lóbulo inferior izquierdo, la língula y segmento basal posterior del lóbulo inferior derecho. Mínimo derrame pleural bilateral más acentuado a izquierda. Cambios postquirúrgicos en el mediastino caracterizados por leve derrame pericárdico y escaso neumomediastino. Alambres de esternotomía de línea media continuos. No se observa linfonodos aumentados de tamaño. Linfonodos hiliar derecho y mediastínico calcificados. Esqueleto torácico sin lesiones destructivas. Cambios degenerativos en columna dorsal. Tenues imágenes escleróticas de aspecto no agresivo en arcos costales bilaterales. Escaso enfisema de partes blandas en la región cervical antero inferior y de la pared abdominal anterior., también en contexto postquirúrgico.
IMPRESIÓN: Examen negativo para tromboembolismo pulmonar. Mínimo derrame pleural bilateral con atelectasias parciales bilaterales de predominio basal izquierdo. Cambios postquirúrgicos de cardiocirugía reciente según lo descrito. Resto sin cambios significativos.